Tomografía computada de tórax

Hallazgos:
Árbol tráqueo-bronquial principal permeable. Grandes vasos mediastínicos de trayecto y calibre normal. Pulmones hipoinsuflados, con focos de densidad en vidrio esmerilado en segmento basal posterior derecho, lingular y basales izquierdos, sugerentes de focos de contusión pulmonar. Leve derrame pleural y moderado neumotórax izquierdos. No se observa linfonodos mediastínicos aumentados de tamaño. Corazón de tamaño normal, con 3 stents coronarios. Suturas de esternotomía continuas. Rasgos de fractura sin desplazamiento ni conminución significativas de 3er a 7° arcos costales izquierdos.

Impresión diagnóstica:
Fracturas costales izquierdas con focos de contusión pulmonar bilateral y neumotorax minimo ipsiltateral.